Informe de TC de tórax

Descripción de hallazgos:
Traqueostomía bien situada. Vía aérea central permeable, adquisición en espiración. Persiste de similar cuantía y distribución en el derrame pleural loculado izquierdo, con engrosamiento y realce pleural, mayor contenido hiperdenso en el receso posterior, de aspecto hemático. Toracostomía amplia en el 9º espacio intercostal izquierdo posterior. Ha aumentado el derrame pericárdico, actualmente moderado, con realce y engrosamiento del pericardio, de aspecto inflamatorio. Leve aumento de tamaño de algunas adenopatías axilares izquierdas. Se ha retirado el catéter central derecho y se ha instalado catéter central izquierdo con extremo distal en vena cava superior. El derrame pleural derecho leve a moderado, de leve mayor cuantía, también hay leve realce y engrosamiento de las hojas pleurales. Discreto engrosamiento septal liso pulmonar bilateral y algunas opacidades en vidrio esmerilado perihiliares, de aspecto congestivo. El resto del examen sin cambios significativos que consignar.